INFORME DE TC DE TÓRAX

HALLAZGOS:
La lesión target del lóbulo superior izquierdo mide 1,41 cm. Persiste el compromiso pulmonar difuso bilateral y las imágenes de aspecto quístico con bronquiectasias en el lóbulo inferior izquierdo. No se observa derrame pleural. Corazón de tamaño normal. Linfonodos mediastínicos sin variaciones. Grandes vasos de configuración y calibre normal. INFORME PACIENTE PROTOCOLO SEGÚN RECIST LESIONES TARGET Nº|Órgano|Subsitio|Medidas (mm)| 1|Pulmón|LSI|14.1| ||Sumatoria Total|14.1| LESIONES NO TARGET Nº|Órgano|Subsitio|| 1|Pulmón derecho|LSD|Presente Ä | 2|Pulmón derecho|LM|Presente Ä | 3|Pulmón izquierdo|LSI|Presente Ä | 4|||| LESIONES NUEVAS Nº|Órgano|Subsitio|Medidas (mm)| 1|||| 2|||| 3||||